Hallazgos:
Árbol traqueo-bronquial principal permeable. Secreciones traqueales. Asimetría se las cuerdas vocales. Enfisema centrolobulillar, paraseptal y pancacinar, con algunas bulas apicales derechas. Masa de aspecto neoplásico, centrada en el segmento apicoposterior del LSI, de contornos espiculados, heterogénea, con algunas calcificaciones e imágenes cistoideas en su espesor. Mide aproximadamente 42 x 69 x 93 mm en sus diámetros principales. Ocluye bronquios segmentarios del LSI, con atelectasia parcial de este, y se extiende hacia el hilio izquierdo donde contacta la arteria pulmonar izquierda y el bronquio principal, sin ocluirlo. Contacta la pleura mediastínica, el cayado aortico y la arteria subclavia izquierda. No se puede descartar compromiso vascular de las estructuras señaladas en este estudio no constrastado. Se observan algunas opacidades nodulares adyacentes que puede corresponder a lesiones satélites, y un foco de condensación más periférico. Se asocia a engrosamiento septal de todo el lóbulo superior. La lesión se extiende hacia el lóbulo inferior izquierdo por detrás del bronquio fuente izquierdo. También rodea los bronquios para los segmentos basales en el segmento superior del lóbulo inferior. Hiperinsuflación compensatoria del LII, con dos imágenes quísticas de paredes irregulares de 21 x 17 mm y de 7 x 8 mm en el plano axial, en el segmento superior del LII. Opacidades en vidrio esmerilado en el LID, posiblemente inflamatorias. No se observa derrame pleural. Corazón de tamaño normal. Calcificaciones coronarias y del plano valvular aortico. Aorta y arteria pulmonar de calibre normal. Placas calcificadas parietales aorticas. Adenopatías mediastínicas e hiliares ipsilaterales de hasta 21 mm de diámetro. Esqueleto torácico sin lesiones traumáticas ni infiltrativas evidentes. Aparente engrosamiento parietal vesicular.

Impresión:
Masa de aspecto neoplásico del LSI con extensión al lóbulo inferior y compromiso hiliar, que contacta la pleura mediastinica y vasos arteriales, según lo descrito. Engrosamiento septal y lesiones nodulares en el resto lóbulo superior izquierdo que sugiere una linfangitis carcinomatosa. Adenopatías mediastínicas e hiliares izquierdas. Lesiones quísticas irregulares del LII, de naturaleza indeterminada. Enfisema buloso. Ateromatosis aorto-coronaria y calcificaciones del plano valvular aortico. Aparente engrosamiento parietal vesicular.